Tomografía computada de tórax
Hallazgos: Árbol tráqueo bronquial principal permeable. No se observan imágenes de condensación ni nódulos sospechosos. Superficies pleurales y pericardio sin alteraciones. Corazón de tamaño normal. Grandes vasos mediastínicos de calibre y trayecto normales. En el mediastino anterior se observa remanente de tejido tímico de aproximadamente 12 x 14 x 20 mm. No se observan linfonodos mediastínicos aumentados de tamaño. Esqueleto torácico sin lesiones traumáticas ni destructivas. Incidentalmente se observa esteatosis hepática.
Impresión: Remanente de tejido tímico en el mediastino anterior. Esteatosis hepática.